Informe de TC de tórax
Antecedentes clínicos estenosis aórtica severa. Hallazgos. Válvula aórtica bicúspide tipo Sievers 1, tricomisural con rafe fusionado derecha- izquierda. Calcificación severa de rafe y velos valvulares. Score de calcio medido en 1648 UA. Pequeña calcificación grado 1 del anillo valvular, considerada dentro de las mediciones del anillo. La medida del anillo valvular son las siguientes: Área 3,42 cm2. Perímetro de 6,8 cm. Diámetro máximo 2,34 cm. Diámetro mínimo 1,75 cm. Diámetro medio 2,05 cm. Origen habitual de las arterias coronarias. La distancia de la coronaria izquierda desde el anillo es de 11 mm. Distancia desde CD es de 12 mm. Distancia unión sino tubular es de 20 mm. Seno de Valsalva. 33 x 30 x 30 mm. STJ 30 x 29. Mejor proyección de trabajo. LAO 6 CAUD 26 Aorta torácica con dilatación en porción tubular ascendente y leve ateromatosis de aorta descendente. No se identifican flap de disección ni hematoma murales. Restantes medidas de la aorta son las siguientes: Aorta tubular ascendente 42 x 41 mm. Aorta ascendente distal 33 x 32 mm. Cayado aórtico 26 x 27 mm. Istmo aórtico 23 x 24 mm. Aorta descendente proximal 23 x 23 mm. Aorta descendente supradiafragmática 20 x 21 mm. Tronco braquiocefálico permeables, de calibre normal. Origen común de AC común izquierda desde tronco braquiocefálico como variante. Elongación del tronco braquiocefálico grado 1 no calcificada. Aorta abdominal con diámetro mínimo de 11,6 mm, grado calcificación 1, elongación 0. Duplicación de la arteria renal derecha, sin áreas de estenosis. Arteria renal izquierda de calibre normal, no estenótica. Eje iliofemoral: Derecho: Ilíaca común: Diámetro mínimo 10,5 mm, grado calcificación 0, elongación 0. ilíaca externa: Diámetro mínimo 6, 5 mm, grado calcificación 0, elongación 1. Femoral común derecha a nivel de cabeza femoral: Diámetro mínimo 7mm, grado calcificación 0, elongación 0. Izquierdo: Ilíaca común: Diámetro mínimo 9,5 mm, grado calcificación 1, elongación 0. Femoral externa: Diámetro mínimo 6,5mm, grado calcificación 0, grado elongación 1. Femoral común izquierda a nivel de cabeza femoral: Diámetro mínimo de 7 mm, grado calcificación 1 posterior elongación 0. Arterias subclavia derecha con diámetro mínimo de 5 mm. Arteria subclavia izquierda con diámetro mínimo de 5 mm. Corazón con leve hipertrofia concéntrica ventricular izquierdo y engrosamiento sigmoideo del septo ventricular en la base, de 13 mm. Tracto salida de amplitud normal. No hay evidencias de dilatación de cavidades, con diámetro ventricular izquierdo de 3. 4 cm el fin de diástole. Aurícula izquierda de tamaño normal. Moderadas calcificaciones en arterias coronarias. En parénquima pulmonar no se identifican focos de condensación. Bandas atelectásicas subsegmentarias en lóbulo superior izquierdo y aspecto de enfermedad la vía aérea pequeña bilateral. No hay evidencias de derrame pleural. Como hallazgo incidental se observan lesiones de aspecto quístico hepáticas no de hasta 16 mm y pequeños quistes corticales simples bilaterales no mayor de 5 mm. Imagen de vascular hepática de 10 mm que probablemente correspondan a angioma hipervascular. Divertículos aislados en colon sigmoides no complicados.
Impresión: Válvula aórtica bicúspide funcional por un rafe calcificado, tricomisural. Importante esclerosis valvular aórtica. Dilatación de la aorta tubular ascendente. Ateromatosis aorto coronaria. Ejes íleo femorales de amplitud suficiente.